Hallazgos: Signos de lobectomía superior izquierda. Clips quirúrgicos en hilio izquierdo. Árbol traqueo-bronquial principal permeable. No se observa imágenes de condensación. Los nódulo sólidos descritos en examen previo de 4 mm en segmento anterior de lóbulo superior derecho (imagen 146), paracisural derecho de 5 mm (imagen 210) y basal anterior izquierdo de 4 mm (imagen 119) no presentan variaciones. No se observa nuevos nódulos de carácter sospechoso. Nódulo calcificado en lóbulo superior derecho. Corazón de tamaño normal. Mínima cantidad de líquido pericárdico, sin cambios respecto estudio previo. Grandes vasos mediastínicos de calibre y trayecto normales. No se observa linfonodos mediastínicos ni axilares aumentados de tamaño. Cambios degenerativos en columna dorsal. No se identifican lesiones de aspecto infiltrativo ni destructivo evidentes. Reservorio de quimioterapia en región pectoral derecha, con extremo distal del catéter en vena cava superior.
Impresión: Pequeños nódulos pulmonares estables en tamaño y número.